Informe de TC de tórax
Hallazgos: Árbol tráqueo-bronquial principal permeable. Grandes vasos mediastínicos de trayecto y calibre normal. Placas calcificadas en las paredes aorticas. Escasas imágenes de enfisema pulmonar. Nódulo calcificado de 8mm en segmento superior del lóbulo inferior izquierdo, en relación a la cisura mayor, que no ha experimentado cambios respecto a estudio anterior (25/01/10) Nódulo calcificado de 3 cm (en plano oblicuo cráneo caudal) ubicado entre segmentos basal lateral y anterior del lóbulo inferior izquierdo, de bordes irregulares, bien definidos, que mantiene similares características respecto a tomografía previa. En el estudio contrastado experimenta un realce máximo de 18 UH con respecto al basal. Nódulo de 4 mm en el segmento anterior de ambos lobulos superiores, ya presentes en examen previo y sin cambios. No se observa derrame pleural. No se observa linfonodos mediastínicos aumentados de tamaño. Corazón de tamaño normal.
Impresión diagnóstica: Nódulos pulmonares estables en tamaño.